TOMOGRAFÍA COMPUTADA DE TÓRAX

HALLAZGOS:
Árbol traqueo-bronquial principal permeable. No se observa focos de condensación. Los nódulos pulmonares del lóbulo medio (imágenes 62, 71 y 82) no presentan cambios significativos respecto a estudios previos, el mayor de ellos mide 4 mm. Los dos de ubicación más caudal, posiblemente correspondan a fenómenos de impactación mucosa. Corazón de tamaño normal. No se observa derrame pericárdico. Grandes vasos mediastínicos de trayecto y calibre normales. Ateromatosis aorto-coronaria calcificada. No se observa engrosamiento ni derrame pleural. No se observa linfonodos mediastínicos o hiliares aumentados de tamaño. Esqueleto torácico sin lesiones óseas traumáticas ni destructivas.

IMPRESIÓN:
Examen sin variaciones respecto a estudio previo.